TC de tórax
Hallazgos: Vía aérea principal permeable. Han aparecido bronquiectasias cilíndricas en los segmentos anterior y posterior de lóbulo superior derecho, lóbulos medio e inferior derecho, língula y lóbulo inferior izquierdo. Se asocia a retracción del parénquima en el ápice derecho. Han aparecido focos de relleno alveolar parchados de predominio peribroncovascular y periférico en lóbulos superior derecho, medio e inferior derecho, lóbulo superior izquierdo y língula. No se observan nódulos pulmonares sospechosos. Persiste derrame pleural izquierdo, de moderada cuantía y leve a derecha. Persiste mínimo neumotórax derecho. Aumento de calibre de arteria pulmonar, actualmente mide 29 mm (21 mm previamente). Defecto de llene central en la vena braquiocefálica derecha, compatible con trombo. El resto de los grandes vasos del mediastino permeables y de calibre conservado. También hay dilatación y un defecto de llene central en la rama de arteria pulmonar para el segmento medial del lóbulo medio compatible con trombos y otros dudosos defectos subsegmentarios bibasales. Catéter central izquierdo con extremo distal en vena cava superior. Corazón de tamaño normal. Leve derrame pericárdico, sin cambios. Han aparecido adenopatías subcarinales. Leve enfisema de partes blandas del hemitórax derecho. Resto del examen sin cambios.
Impresión: Han aparecido múltiples focos de relleno alveolar bilateral y bronquiectasias bilaterales. Ha disminuido el derrame pleural, persistiendo a izquierda de moderada cuantía. Mínimo neumotórax derecho. Trombosis venosa profunda braquiocefálica derecha y tromboembolismo pulmonar segmentario del lóbulo medio, de aspecto reciente.